TOMOGRAFÍA COMPUTADA DE TÓRAX
DESCRIPCIÓN DE HALLAZGOS: Árbol traqueo-bronquial principal permeable. No han aparecido nódulos pulmonares sospechosos y los pequeños nódulos de la língula y segmento basal lateral del lobulo inferior derecho no han experimentado crecimiento (imagen 223 y 237 respectivamente). Superficies pleurales y pericárdicas sin alteraciones. Corazón de tamaño normal. Ateromatosis coronaria Grandes vasos mediastínicos de trayecto y calibre conservados. Linfonodo periesofágico de 6mm , sin cambios. No se identifican linfonodos mediastínicos aumentados de tamaño. No han aparecido lesiones infiltrativas ni destructivas evidentes en el esqueleto torácico. Espondilosis y osteocondrosis dorsolumbar. Pequeño nodulo hipodenso del lobulo tiroideo sin cambios.
IMPRESIÓN: Estabilidad del tamaño de los nódulos pulmonares, inespecíficos. Ateromatosis coronaria.